TOMOGRAFÍA COMPUTADA DE TÓRAX

DESCRIPCIÓN DE HALLAZGOS:
Árbol traqueo bronquial principal permeable. Diminutos divertículos en bronquios principales, sin significado patológico específico. No se observan nódulos ni imágenes de condensaciones. Superficies pleurales y pericardio sin alteraciones. No se observa neumomediastino. Grandes vasos mediastínicos de calibre y trayecto normales. Corazón de tamaño normal. No se observan linfonodos mediastínicos aumentados de tamaño. Esqueleto torácico sin lesiones traumáticas ni destructivas evidentes.

IMPRESIÓN:
Examen sin hallazgos patológicos.